Descripción de hallazgos: Árbol tráqueo-bronquial principal permeable. Leve engrosamiento bronquial bilateral, algo más destacado en los lóbulos inferiores. Tenues áreas de menor atenuación del parénquima pulmonar y menor vascularización con patrón en mosaico. Finas bandas atelectásicas bibasales. Disminución de volumen del lóbulo medio. No se identifican focos de condensación. Pequeños nódulos pulmonares no mayores de 4 mm. (al menos 8). Grandes vasos mediastínicos de calibre y trayecto normal. No se identifica derrame pleural. No se observan adenopatías mediastínicas. Corazón de tamaño normal. Leve derrame pericárdico. Ateromatosis calcificada de arterias carótida común izquierda, subclavia izquierda y aorta torácica. Lesión escelrótica de la 6 costilla derecha.
Impresión: Signos inflamatorios bronquiales y de atrapamiento aéreo. Atelectasia parcial del lóbulo medio. Pequeños nódulos pulmonares de naturaleza indeterminada. Leve derrame pericárdico.